TC de tórax
Hallazgos: Examen técnicamente adecuado, con buena opacificación de la arteria pulmonar y sus ramas. No se observan defectos de llene en el árbol arterial pulmonar compatibles con trombos. Tronco de la arteria pulmonar de 30 mm de diámetro. Aumento de tamaño de ambas cámaras cardiacas , con relación VD/VI < 1. Grandes vasos mediastínicos sin alteraciones. Ateromatosis cálcica de la aorta y de las arterias coronarias No se observan linfonodos mediastínicos aumentados de tamaño. No se observa derrame pleural Tráquea y bronquios principales permeables. Bronquiectasias cilíndricas bilaterales de predominio basal. Opacidades parenquimatosas de relleno alveolar difusas, parcheadas bilaterales, compatibles con focos de condensación. Imágenes en vidrio esmerilado bilaterales difusas y simétricas sin evidente ápico basal. Imagen cavitada en segmento inferior del lóbulo superior derecho con contenido partes blandas en su interior .
Impresión: Examen sin evidencias de tromboembolismo pulmonar. Foco de condensación multilobar. Lesion cavitada lobulo superior derecho. Enfermedad intersticial pulmonar difusa fibrosante.